Descripción de hallazgos: Se logra adecuado contraste a nivel de arteria pulmonar y sus ramas segmentarias. Se identifican defectos de llene endoluminales de rama subsegmentaria del segmento apicoposterior del lóbulo superior izquierdo y rama segmentaria del segmento lateral del lóbulo medio compatibles con trombos. Arteria pulmonar de calibre normal, mide hasta 24 mm de diámetro máximo. La relación ventrículo derecho - ventrículo izquierdo es mayor a 1 y no se observa desviación significativa del tabique interventricular hacia la izquierda. No se observa derrame pericárdico. Aorta torácica y troncos arteriales supraaórticos de calibre normales y permeables. Enfermedad ateromatosa aórtica. Árbol tráqueo-bronquial principal de calibre normal y permeable. Focos de condensación en lóbulos inferiores, mayor a izquierda y en el apicoposterior del lóbulo superior izquierdo, asociado a densidades centrolobulillares, sugerentes de origen infeccioso. Leve derrame pleural bilateral, mayor a derecha. No hay neumotórax. No se observa linfonodos mediastínicos mayores a 10mm. Linfonodo subcarinal calcificado. Sonda enteral avanzada a abdomen. Tubo traqueal con extremo distal a 3,5cm de la carina. Vía venosa yugular derecha con extremo distal en vena cava superior.
Impresión: Signos de tromboembolismo pulmonar subsegmentario bilateral. Aumento de la relación VD/VI, lo que puede traducir sobrecarga ventricular. Focos de condensación bilaterales compatibles con focos neumónicos. Leve derrame pleural bilateral. Enfermedad ateromatosa aórtica.